Informe de TC de tórax
Hallazgos: Traquea y bronquios principales permeables. Bronquiectasias cilíndricas en los lóbulos inferiores. No se observa focos de condensación en ambos parénquimas pulmonares. Nódulo de 7 mm en el aspecto inferior del lóbulo superior derecho. Pequeño nódulo de 3 mm en el segmento anteromedial del lóbulo inferior izquierdo. No se identifica derrame pleural. Aorta de calibre conservado, permeable. Ateromatosis. No se observa linfonodos mediastínicos mayores de 10 mm de diámetro. Corazón de tamaño normal. No se observa derrame pericárdico. Nódulos tiroideos bilaterales.
Impresión diagnóstica: Nódulos pulmonares de aspecto tomográfico indeterminado. Bronquiectasias cilíndricas en los lóbulos inferiores. Nódulos tiroideos.